Tomografía computada de tórax

Hallazgos:
Árbol traqueo-bronquial principal permeable. Pulmones bien insuflados, sin imágenes de condensación ni nódulos. Atelectasias subsegmentarias en ambos lóbulos inferiores, lóbulo medio y língula. Leve derrame pleural izquierdo con pequeños engrosamientos de la pleura en la región superior. Corazón de tamaño normal. Pericardio sin alteraciones. Grandes vasos mediastínicos de trayecto y calibre normales. Ateromatosis cálcica del arco aórtico. Adenopatías paracardíaca de 9 mm, periesofágica de 11 mm, pequeñas de cadenas mamarias. Linfonodos supraclavicular izquierda y axilares levemente aumentados de tamaño. Esqueleto torácico sin lesiones.

Impresión diagnóstica:
Adenopatías paracardiaca, de cadenas mamarias y periesofágica. Linfonodos axilares y supraclavicular levemente aumentados de tamaño. Leve derrame pleural izquierdo con pequeños engrosamiento pleurales asociados. Ateromatosis cálcica del arco aórtico.